TC de tórax
Hallazgos: Arteria pulmonar de calibre normal, permeable. No se observan defectos de llene sugerentes de trombo embolismo pulmonar. Aorta permeable de calibre normal. Corazón de tamaño normal. No se observa derrame pericárdico. No se observan adenopatías mediastínicas ni hiliares. Tráquea y bronquio principales permeables. Pulmones bien insuflados sin focos de condensación ni masas. No se observa derrame pleural ni neumotórax.
Impresión diagnóstica: Examen sin signos de tromboembolismo pulmonar.